TC de tórax
Descripción de hallazgos: Árbol traqueo-bronquial principal permeable. Opacidades lineales de aspecto residual en el segmento posterior del lóbulo superior derecho y en el basal lateral del lóbulo inferior izquierdo. Ya no se observa nódulo del LSD. Nódulo basal lateral del LI izquierdo de 15 mm. aparentemente residual de nódulo previamente descrito. Nódulo sólido de 15 mm. en segmento basal lateral del LID, de mayor tamaño que en estudio previo. No se observan condensaciones ni derrame pleural. No se observan linfonodos mediastínicos aumentados de tamaño. Corazón de tamaño normal. Pericardio sin alteraciones. Grandes vasos mediastínicos son de trayecto y calibre normales. No se observan lesiones óseas destructivas. Reservorio de quimioterapia en pared torácica superior izquierda con extremo distal de catéter en vena cava superior.
Impresión: Nódulos pulmonares en ambos lóbulos inferiores compatibles con implantes secundarios.